Hallazgos:
Tráquea y bronquios principales permeables. Engrosamiento bronquial difuso. No se observan imágenes de condensación. Tenue opacidad en vidrio esmerilado subpleural bilateral en lóbulos inferiores, posiblemente en relación al hábito tabáquico. Nódulos pulmonares en vidrio esmerilado de 5 mm en segmento superior del lóbulo inferior derecho (imagen 125 serie 5) y en língula (imagen 166 serie 5). Algunos nódulos sólidos menores de 3 mm bilaterales y uno de mayor tamaño de 5 mm lingular (imagen 138 serie 5). Moderado enfisema centroacinar y paraseptal, de predominio en lóbulos superiores y segmentos superiores de ambos lóbulos inferiores. Oclusión de la arteria carótida común izquierda desde su origen, de aspecto crónico. Restantes grandes vasos mediastínicos de calibre y trayecto conservados. Numerosas placas hipodensas parcialmente calcificadas en aorta y vasos supraaórticos. Corazón de tamaño conservado. Calcificaciones en vasos coronarios. Stents en arteria coronaria derecha. No se observa derrame pleural. Mínimo derrame pericárdico. No se identifican adenopatías mediastínicas. Esqueleto torácico sin lesiones de aspecto destructivo ni infiltrativo evidentes.

Impresión:
Nódulos pulmonares subsólidos y sólido de mayor tamaño, de naturaleza indeterminada. Moderado enfisema pulmonar. Ateromatosis aortocoronaria y de vasos supraaórticos. Oclusión de aspecto crónico de la arteria carótida común izquierda.